Tomografía computada de tórax

Hallazgos:
Árbol tráqueo-bronquial principal permeable. Grandes vasos mediastínicos de trayecto y calibre normal. Bandas atelectasicas bibasales y en lóbulo medio. No se observa derrame pleural. No se observa linfonodos mediastínicos aumentados de tamaño. Corazón de tamaño normal. Hernia diafragmática izquierda posterior con contenido adiposo, sin cambios significativos con respecto a examen del 2010.

Impresión:
Hernia diafragmática izquierda posterior sin cambios.